TC de tórax

Hallazgos:
Cáncer testicular, seguimiento. Última tomografía para comparar de diciembre de 2018. Hallazgos. Vía aérea principal permeable, con secreciones en el lumen del bronquio fuente derecho y del bronquio para el segmento basal posterior del lóbulo inferior derecho. No se observa focos de condensación ni nódulos pulmonares. Tampoco derrame pleural. Grandes vasos mediastínicos permeables y de calibre normal. Corazón de tamaño normal, no se observa derrame pericárdico. No se identifican adenopatías. Sin lesiones óseas de carácter agresivo. Posibles secuelas traumáticas costales anteriores izquierdas.

Impresión:
Sin evidencias de diseminación torácica.